TC de tórax

Hallazgos:
Árbol traqueo bronquial principal permeable. No se observan imágenes de condensación ni nódulos sospechosos. Nódulo calcificado de 2 mm en el lóbulo superior derecho, benigno. Superficies pleurales y pericardio sin alteraciones. Corazón de tamaño normal. Grandes vasos mediastínicos de trayecto y calibre normales. No se observan linfonodos mediastínicos aumentados de tamaño. Esqueleto torácico sin lesiones traumáticas ni destructivas. Nódulo tiroideo derecho, hipodenso de 20 mm aproximadamente.

Impresión:
Examen sin evidencia de diseminación intratorácica.